TC de tórax
Hallazgos: Examen limitado por artefacto de movimiento. Realizado en espiración. Árbol traqueo-bronquial principal permeable. Ocupación parcial del bronquio izquierdo por material de baja densidad, posiblemente secreciones. Esófago levemente dilatado en su tercio medio, con contenido hidroaéreo. Han aparecido focos de relleno alveolar en ambos lóbulos inferiores, más acentuados en el LII. Extenso enfisema centrolobulillar de predominio en el tercio medio y apical bilateral. Atelectasias bibasales. Persiste el derrame pleural bilateral, de leve menor cuantía en forma bilateral respecto a estudio previo. No se observa derrame pericárdico. Cardiomegalia. Marcapaso en región pectoral izquierda con electrodos continuos ubicados en la aurícula y VD. Grandes vasos mediastínicos de calibre normales. Calcificación de arterias coronarias. Ateromatosis calcificada aórtica y de vasos supraaórticos. No se observan linfonodos mediastínicos aumentados de tamaño. Resto del estudio sin cambios significativos.
Impresión diagnóstica: Focos nuevos de condensación en ambos lóbulos inferiores, más acentuados a izquierda, que impresionan ser de origen inflamatorio-infeccioso. Moderado derrame pleural bilateral, de leve menor cuantía que en estudio previo, sin signos de loculación, en este estudio no contrastado. Enfisema pulmonar severo.